Informe de TC de tórax

Hallazgos:
Aorta torácica con flap de disección que se origina en aorta descendente. Ya no es evidente la extensión a aorta ascendente vista en control previo. Diámetro de aorta ascendente 3,8 cm. Diámetro de aorta descendente 3,8 cm. No hay extensión a ramas supra-aórticas desde el flap de disección. Aorta abdominal con extensión del flap de disección proveniente de aorta descendente. Del lumen verdadero se origina tronco celíaco, arteria mesentérica superior e inferior y ambas arterias renales. El flap se extiende hasta la bifurcación ilíaca común, sin extensión del flap a las arterias ilíacas externas, a excepción de un segmento proximal de la izquierda. Diámetro máximo de la aorta abdominal a nivel de la emergencia mesentérica superior 2,7 cm. Ya no hay evidencias de derrame pleural. Fina banda atelectásica lineal basal izquierda. No hay derrame pericárdico. Tampoco hay evidencias de lesiones isquémicas renales ni esplénicas. No se observa dilatación patológica ni signos de sufrimiento de asas intestinales. Pequeño quiste hepático derecho, sin cambios respecto a control previo. Resto del estudio sin cambios significativos respecto a control anterior.

Impresión:
Control de disección de aorta torácica. En el presente control no hay evidencias de compromiso de la aorta ascendente, limitándose el flap de disección desde la aorta descendente hasta la bifurcación ilíaca común en forma bilateral. Se ha desarrollado dilatación aneurismática de la aorta abdominal. Resto del estudio sin cambios significativos respecto a control anterior.